Tomografía computada de tórax

Antecedentes clínicos:
Neoplasia mamaria.

Descripción de hallazgos:
Tráquea y bronquios permeables. No se observan focos de condensación ni nódulos sospechosos. Banda atelectásicas subsegmentarias en los lóbulos inferiores. No se observa derrame pleural. Aorta torácica y arteria pulmonar de calibre conservado. Corazón de tamaño normal. No se observan adenopatías hiliares o mediastínicas. Linfonodos cervicales inferiores y axilares normales. Bocio leve. Hemangioma de cuerpos vertebrales. No se observan lesiones destructivas o infiltrativas.

Impresión:
Examen sin hallazgos sugerentes de diseminación en el tórax.